TC de tórax

Hallazgos:
Árbol tráqueo-bronquial principal permeable. Grandes vasos mediastínicos de trayecto y calibre normal. Calcificaciones en arterias coronarias. Pulmones bien insuflados, sin focos de condensación ni nódulos sospechosos. Granulomas pequeños derechos calcificados. Banda de aspecto cicatricial basal derecha. No se observa derrame pleural. No se observa linfonodos mediastínicos aumentados de tamaño. Corazón de tamaño normal.

Impresión:
Granulomas calcificados. Aterosclerosis coronaria.